INFORME DE TC DE TÓRAX

DESCRIPCIÓN DE HALLAZGOS:
Árbol tráqueo-bronquial principal permeable. Grandes vasos mediastínicos de trayecto y calibre normal. Corazón de tamaño normal. Pulmones bien insuflados, sin imágenes de nódulos. Pequeña atelectasia basal izquierda. No se observa derrame pleural. No se observa linfonodos mediastínicos aumentados de tamaño. Reservorio de quimioterapia en tórax izquierdo, no se observa catéter. Sonda gástrica.

IMPRESIÓN DIAGNÓSTICA:
Sin evidencia de diseminación.